Informe de TC de tórax
Hallazgos: Tráquea y bronquios permeables y de calibre normal. Parénquima pulmonar de estructura conservada. Superficies pleurales normales. Grandes vasos de configuración y calibre conservado. Placa de ateromas calcificadas en aorta. Linfonodos mediastínicos sin alteración. Granuloma calcificado en el lóbulo inferior izquierdo.
Impresión: Granuloma calcificado izquierdo. Ateromatosis aórtica.